Tomografía computada de tórax
Hallazgos: Tráquea y bronquios principales permeables, de calibre normal. Pulmones adecuadamente insuflados. Pequeños focos de condensación, redondeados, con áreas de vidrio esmerilado en el segmento apicoposterior del lóbulo superior izquierdo, de predominio central. No se observan nódulos, derrame pleural ni neumotórax. Adenopatía paraaórtica de 10 mm. Corazón de tamaño normal. Sin derrame pericárdico. Grandes vasos mediastínicos de trayecto y calibre normal. Esqueleto torácico sin lesiones infiltrativas ni traumáticas evidentes.
Impresión: Los hallazgos descritos pueden ser vistos en neumonía por COVID-19, pero son inespecíficas y puede estar presente en múltiples procesos infecciosos y no infecciosos. Adenopatía paraaórtica.